TC DE TÓRAX

DESCRIPCIÓN DE HALLAZGOS:
Al comparar con estudios anterior a progresado levemente el compromiso pulmonar intersticial, particularmente con aumento del reticulado periférico. Las opacidades en vidrio esmerilado y bronquiectasias por tracción permanecen sin cambios significativos. No se han agregado focos de condensación. Nódulos pulmonares bilaterales descritos en estudios previos sin variaciones de tamaño. No se observa derrame pleural. Grandes vasos de trayecto normal. La aorta ascendente mide 31 mm y la descendente 24 mm. El tronco de la arteria pulmonar principal mide 24 mm. Corazón sin cambios de tamaño con prominencia de la aurícula izquierda. Linfonodos mediastínicos aumentados de tamaño, también sin variaciones. Pericardio normal.

IMPRESIÓN DIAGNÓSTICA:
Enfermedad pulmonar intersticial fibrosa con signos de leve progresión al comparar con estudio anterior. Nódulos pulmonares sin cambios.